Tomografía computada de tórax

Descripción de hallazgos:
Aorta torácica La válvula presenta morfología tricúspide, con extensa calcificación y engrosamiento de sus velos. Medidas (mm): Diámetros Anillo 23,9 x 19,2 Área anillo: 359 mm² Perímetro anillo: 68,7 Existe calcificación de la continuidad mitroaórtica, que protruye en 5 mm al tracto de salida. Senos de Valsalva 31 Unión sino-tubular 26 Aorta ascendente 31 Distancia tronco izquierdo -anillo : 13 Distancia c. derecha - anillo : 17 Ángulos mejor proyección de trabajo Oblicua anterior izquierda 24°, caudal 3° Aorta abdominal Presenta un diámetro máximo de 20 mm, y un diámetro mínimo de 14 mm calcificacion: leve Los grandes vasos (tronco celíaco, arterias mesentéricas superior e inferior, y arterias renales) se encuentran permeables, con placas cálcicas. No se demostró placas aorticas ulceradas. Arterias ilíacas diámetro mínimo (mm.) Derecha Iliaca común : 9 Iliaca externa : 7 Femoral común : 7 Izquierda Iliaca común : 8,5 Iliaca externa : 6,1 Femoral común : 6,7 Arterias ilíacas diámetro calcificación: Derecha Iliaca común : leve Iliaca externa : leve Femoral común : leve Izquierda Iliaca común : leve Iliaca externa : leve Femoral común : leve Arterias ilíacas tortuosidad: Derecha Iliaca común : leve Iliaca externa : leve Femoral común : leve Izquierda Iliaca común : leve Iliaca externa : leve Femoral común : leve Otros hallazgos: Calcificación de aspecto lateral e inferior del anillo valvular mitral. Cardiomegalia. Adenoma suprarrenal bilateral. Abundantes divertículos de colon. Engrosamiento de la sextas interlobulillares. Granuloma calcificado en el tercio medio campo pulmonar derecho con retracción del parénquima pulmonar adyacente. Algunos nódulos pulmonares de aspecto de linfonodos.

Impresión diagnóstica:
Accesos vasculares iliofemorales de amplitud suficiente. Edema pulmonar intersticial.